TC de tórax

Descripción de hallazgos:
Examen limitado por escasa insuflación lograda y abundantes artefactos de movimiento respiratorio. Árbol traqueo-bronquial principal permeable. Derrame pleural bilateral, mayor a derecha donde es de leve a moderada cuantía, asociado a atelectasia pasiva de los segmentos basales. Parénquima pulmonar sin imágenes evidentes de condensación ni nódulos. Algunos quistes pulmonares bilaterales aislados, el mayor de 12 mm. a izquierda. Banda atelectasia subsegmentaria de aspecto residual basal izquierda Corazón levemente aumentado de tamaño, a expensas del crecimiento de la aurícula izquierda. Leve a moderado derrame pericardico, que mide 15 mm de espesor hacia posterior. Grandes vasos mediastínicos de trayecto y calibre normales. Calcificaciones parietales del cayado aórtico. No se observan linfonodos mediastínicos aumentados de tamaño. Esqueleto torácico sin lesiones óseas destructivas. Cambios degenerativos multisegmentarios de la columna dorsal.

Impresión diagnóstica:
Leve cardiomegalia y derrame pericardico de leve a moderada cuantía. Derrame pleural bilateral, mayor a derecha. Banda atelectasica basal izquierda. Ateromatosis calcificada aortica.